Hallazgos: Árbol tráqueo-bronquial principal permeable. Pulmones adecuadamente insuflados. No se observa focos de condensación ni nódulos. Finas imágenes lineales de aspecto residual en segmentos basales del lobulo inferior derecho, donde se observa además pequeñas densidades centrolobulillares que pueden representar compromiso inflamatorio de la vía aérea pequeña. No hay evidencia derrame pleural ni neumotórax. Linfonodos mediastínicos de tamaño dentro de límites normales. Grandes vasos mediastínicos de configuración y calibre normal. Corazón de tamaño normal. Estructura ósea visible sin alteraciones significativas
Impresión diagnóstica: Las imágenes descritas en el lobulo inferior derecho pueden corresponder a un cuadro inflamatorio/infeccioso con compromiso de la vía aérea periférica. No se observa signos sugerentes de diseminación intratoracica de su enfermedad de base.